TC de tórax
Hallazgos: Tráquea y bronquios principales permeables. Atelectasia completa cicatricial del lóbulo medio. Moderado a severo enfisema de predominio centro-lobulillar de distribución difusa en ambos pulmones. No se observan nódulos pulmonares. Superficies pleurales normales. Grandes vasos de configuración y calibre conservado. Ateromatosis aórtica. Corazón de tamaño normal. No se observan linfonodos hiliares o mediastínicos aumentados de tamaño. Glándulas suprarrenales normales.
Impresión diagnóstica: Enfisema pulmonar. Atelectasia cicatricial del lóbulo medio.